Tomografía computada de tórax

Descripción de hallazgos:
Vía aérea principal permeable. Leve engrosamiento bilateral de las paredes bronquiales. Enfisema paraseptal y centrolobulillar moderado de predominio en lóbulos superiores. No se observa focos de condensación. Persisten los pequeños nódulos en el lóbulo inferior derecho de hasta 3.6 mm, sin cambios. No se observa nódulos sospechosos. Derrame pleural izquierdo leve con densidad líquido, asociado a atelectasia parcial del lóbulo inferior. El engrosamiento pleural focal de 6 mm en el plano de la cisura mayor izquierda tampoco presenta cambios significativos. Tronco de la arteria pulmonar de calibre normal, sin embargo sus ramas principales se encuentran aumentadas de calibre. Extensas placas de ateroma parietales mixtas aórticas, de superficie irregular. Dilatación sacular focal del aspecto lateral izquierdo del arco aórtico, presente en TC previa. Corazón aumentado de tamaño, con marcado crecimiento de la aurícula izquierda. Calcificaciones en los planos valvulares aórtico y mitral y en arterias coronarias. No se observa derrame pericárdico. No se observa linfonodos mediastínicos mayores de 10 mm. Tiroides algo aumentada de tamaño. Signos de daño hepático crónico y severa ascitis. Acuñamiento del cuerpo vertebral L1.

Impresión diagnóstica:
Leve derrame pleural izquierdo. Enfisema pulmonar. Nódulos pulmonares derechos estables. Ateromatosis aórtica y coronaria, con pequeño aneurisma sacular del arco aórtico. Cardiomegalia con crecimiento de la aurícula izquierda. Fractura por aplastamiento de L1.